HALLAZGOS: Examen técnicamente adecuado, logrando adecuada opacificación de la arteria pulmonar y sus ramas. No se observan defectos de llene en el árbol arterial pulmonar compatibles con trombos. Tronco de la arteria pulmonar levemente dilatado, mide 32 mm. Corazón aumentado de tamaño con leve dilatación de las cavidades derechas y algunos signos sugerentes de hipertrofia VD. Además se identifica imagen sugerente de comunicación interventricular, posiblemente foramen oval permeable. Calcificaciones en vasos coronarios. Aorta de calibre límite normal y trayecto tortuoso, mide hasta 40 mm en segmento torácico ascendente. Extensa ateromatosis mixta en aorta y vasos supraaórticos. En este estudio no dirigido, se identifica en aorta descendente una imagen parietal excéntrica hipodensa marginada por placas de calcio, que puede corresponder a un pequeño hematoma intramural antiguo parcialmente calcificado o a una placa mixta. No asocia cambios de los tejidos periaórticos adyacentes. Adenopatías hiliares bilaterales, de hasta 16 mm a izquierda. El resto de linfonodos mediastínicos menores de 10mm. No se observa derrame pericárdico. Tráquea y bronquios fuentes permeables. Engrosamiento bronquial difuso, de predominio en lóbulos inferiores. Secreciones traqueobronquiales, con imagen de ocupación con contenido hipodenso del bronquio para el lóbulo inferior derecho asociado a atelectasia distal de segmentos basales. Masa pulmonar de contornos lobulados y de bordes de bordes definidos, con densidad de partes blandas y realce algo heterogéneo, mide 40 x 28 mm en sus diámetros axiales. Esta lesión amputa los bronquios y estructuras arteriales vasculares segmentarias y contacta la pleura. Opacidad nodular de 6 mm en segmento anterior del lóbulo superior derecho. Derrame pleural laminar bilateral y leve engrosamiento de las láminas pleurales hacia las bases, sin identificar áreas nodulares categóricas. Múltiples placas pleurales calcificadas bilaterales en porciones inferiores y en pleuras diafragmáticas. Enfisema centroacinar algo confluente y mínimo paraseptal, de predominio en lóbulos superiores. No se observa imágenes de condensación. Esqueleto torácico sin lesiones destructivas evidente. Colelitiasis.
IMPRESIÓN DIAGNÓSTICA: Examen sin evidencias de tromboembolismo pulmonar. Masa pulmonar en el lóbulo inferior izquierdo con aspecto de neoplasia primaria, asociado a numerosas adenopatías hiliares bilaterales. Imagen de ocupación endoluminal del bronquio para el lóbulo inferior derecho, con atelectasia lobar parcial Enfisema pulmonar moderado. Placas pleurales calcificadas sugerentes de exposición a asbesto o secundario a un proceso inflamatorio crónico pleural, correlacionar con antecedentes. Derrame pleural bilateral laminar. Extensa ateromatosis aórtica. Dilatación de cavidades cardíacas derechas, con signos de hipertrofia ventricular derecha. Dilatación del tronco la arteria pulmonar, lo que traduce hipertensión pulmonar. Ateromatosis de vasos coronarios.